Tomografía computada de tórax
Hallazgos: Adecuada opacificación de arteria pulmonar, la que es de calibre normal a nivel de su tronco principal. Se identifica defectos de llene en las ramas de la língula y basal posterior del lóbulo inferior izquierdo, compatible con trombos. Traquea y bronquios principales permeables. Linfonodos mediastínicos de tamaño dentro de límites normales. Pulmonares regularmente insuflados. Bandas atelectásicas basales bilaterales. Tenues opacidades en vidrio esmerilado e imágenes de árbol en brote en el lóbulo inferior derecho. No se observa derrame pleural ni neumotórax. Corazón de tamaño normal, sin signos de derrame pericardico. Relación VD:VI menor a 1. Contenido denso con densidad cálcica en la vesícula, compatible con colelitiasis. Imágenes calcificadas de hasta 6mm en el hígado, inespecíficas. Abundante circulación colateral venosa en el hemitórax derecho, sin visualización de vena subclavia. Masa con densidad de partes blandas en noveno arco costal izquierdo, mide 2 cm., presenta 50 HU.
Impresión: Tromboembolismo pulmonar de ramas lingular y basal posterior izquierda, no asociado a signos de sobrecarga ventricular derecha ni hipertensión pulmonar. Bandas atelectásicas bibasales en algunas áreas algo nodulares y opacidades con patrón en árbol en brote en ambos lóbulos inferiores que pudieran corresponder a bronquiolitis. De estimarse clínicamente necesario pudiera ser de utilidad controlar una vez resuelto cuadro actual. Masa de partes blandas en aspecto lateral de noveno arco costal izquierdo, que dado los antecedentes clinicos pudiera corresponder a una localización secundaria. Abundante circulación colateral venosa en el hemitórax derecho con ausencia de visualizacion de vena subclavia, no se puede descartar trombosis subclavia. Colelitiasis.